HALLAZGOS: Adecuado contraste de arteria pulmonar y ramas principales. Defectos de llene compatibles con trombos en ramas arteriales segmentarias y subsegmentarias en todos los lóbulos de ambos pulmones. Dilatación del tronco de la arteria pulmonar (mide 32 mm). Corazón levemente aumentado de tamaño con una relación ventrículo derecho - ventrículo izquierdo igual a 1 y crecimiento de la aurícula derecha. Derrame pericardico laminar. Aorta torácica de calibre conservado, con algunas placas de ateromas parietales parcialmente calcificadas. Linfonodos mediastínicos de tamaño normal. Vía aérea principal permeable. No se observa imágenes de condensación. No se observa derrame pleural ni neumotórax. Marcapasos en pared torácica anterior izquierda con electrodo con extremo en ventrículo derecho. Aumento de tamaño de la glándula tiroides con algunas imágenes nodulares hipodensas bilaterales. Pequeña hernia hiatal por deslizamiento. Hernia diafragmática posterior derecha con contenido adiposo. Pequeño foco esclerótico en 7mo arco costal posterior derecho, inespecífico.
IMPRESIÓN DIAGNÓSTICA: Tromboembolismo pulmonar multisegmentario bilateral. Signos de hipertensión pulmonar Cardiomegalia. Bocio nodular. Ateromatosis cálcica aórtica.